INFORME DE TC DE TÓRAX

DESCRIPCIÓN DE HALLAZGOS:
Árbol tráqueo-bronquial principal permeable. Grandes vasos de trayecto y calibre normal. No se observan imágenes de condensación ni nódulos. No se observa derrame pleural. Linfonodos mediastínicos sin cambios al comparar con estudio previo. Corazón de tamaño normal. Cuerpo extraño lineal que ocupa aurícula y ventrículo derecho. El timo ha disminuido de tamaño al compara con previo.